Descripción de hallazgos:
El árbol traqueo bronquial principal se observa permeable. Patrón de atenuación en vidrio esmerilado y reticulo intrlalobulillar de distribución cortical, que compromete ambos pulmones, con predominio en las bases, sin cambios significativos. No se observa panalización. Se identifica algunos espacios aereos hiperlucidos aislados de 5 a 6 mm , algunos de bordes bien definidos. No se observa nódulos centrolobulillares ni respeto subpleural. Las estructuras vasculares mediastínicas no presentan alteraciones. No se observa linfonodos mediastínicos mayores de 10 mm en el eje menor. Calcificaciones parietales aórticas. Calcificaciones coronarias. Cámaras cardíacas de tamaño normal.

Impresión:
Enfermedad pulmonar intersticial difusa sin elementos categóricos de fibrosis. Puede corresponder a una NSIP. Si existe antecedente de tabaquismo, cabe considerar en el diagnóstico diferencial una neumonia descamativa. Ateromatosis cálcica aórtica y coronaria.